TC de tórax
Hallazgos: Examen técnicamente adecuado, con buena opacificación de la arteria pulmonar y sus ramas. No se observan defectos de llene en el árbol arterial pulmonar compatibles con trombos. Tronco de la arteria pulmonar de 27 mm de diámetro. Cámaras cardiacas de tamaño conservado, con relación VD/VI < 1. Discreta Ateromatosis del plano valvular aórtico. Grandes vasos mediastínicos sin alteraciones. Leve ateromatosis aórtica parcialmente calcificada. No se observan linfonodos mediastínicos aumentados de tamaño. Superficies pleurales y pericardio sin alteraciones. Árbol traqueo-bronquial principal permeable. Pulmones adecuadamente insuflados, sin imágenes de condensación. En el segmento basal anterior del lóbulo inferior derecho se observa un nódulo sólido de 5 mm, de aspecto indeterminado. Esqueleto torácico sin lesiones traumáticas ni infiltrativas evidentes. Cambios degenerativos de columna dorsal. Nódulos tiroideos de hasta 22 mm. Imágenes de aspecto quístico hepáticas de hasta 32 mm. En la porción visible de la fosa renal derecha se observa aparente lesión focal visualizada de forma parcial con densidad de tejido adiposo, que impresiona tener leve efecto de masa sobre el parénquima hepático adyacente, mide hasta 65 mm.
Impresión: Examen sin evidencias de tromboembolismo pulmonar. Nódulo pulmonar derecho de aspecto indeterminado. Posible lesión focal del retroperitoneo de la fosa renal derecha con densidad grasa. Si se estima clínicamente necesario se sugiere evaluación con TC de abdomen y pelvis con contraste. Lesiones focales hepáticas de aspecto quístico. Nódulos tiroideos.